Tomografía computada de tórax

Hallazgos:
Arbol traqueo-bronquial principal permeable. Engrosamiento bronquial derecho, mayor en el lóbulo inferior, asociado a engrosamiento de septos interlobulillares de contornos liso, sin embargo asimétrico. Opacidades en vidrio esmerilado paribonquial en el lóbulo superior y lóbulo inferior derecho, algunos de distribución peribronquial y otros periféricos. Disminución de volumen de aspecto cicatricial y bronquiectasias ciclíndricas en el lóbulo medio. Imagen quística de pared engrosada que mide 18 mm ubicada en segmento posterior del lóbulo superior derecho. Enfisema centroancinar de predominio en lóbulos superiores. No hay derrame pleural. Grandes vasos mediastínicos de trayecto conservado. Leve aumento de calibre del tronco de la pulmonar. Corazón de tamaño normal. Adenopatías mediastínicas confluentes que se distribuyen por las regiones paratraqueales y subcarinal. Imagen de partes blandas que ocupa la región hiliar derecha rodeando los bronquios. Adenopatía supraclaviculares, de mayor tamaño a izquierda. Esqueleto óseo con algunos cambios degenerativos de los cuerpos vertebrales.

Impresión diagnóstica:
Enfisema pulmonar. Neoplasia pulmonar con signos de compromiso linfático a derecha. Las opacidades en vidrio esmerilado pueden estar en contexto de un compromiso inflamatorio-infeccioso o eventualmente neoplásico. Adenopatías mediastínicas y supraclavicular izquierda.